TC de tórax
Hallazgos: Árbol tráqueo-bronquial principal permeable. Signos de lobectomía media. Extenso foco de condensación del segmento posterior del LSD y de gran parte del LID, asociado atelectasias basales y leve derrame pleural ipsilateral. El nódulo pulmonar en el LID descrito en el examen previo, no se visualiza en este control, en su lugar se observa una pequeña área nodular hipodensa, que pudiese corresponder a necrosis de la lesión. Material de sutura adyacente. Persisten áreas de enfisema pulmonar centrolobulillar y paraseptal y el nódulo pulmonar en LSI de 5 mm, sin cambios respecto a examen previo. Tenues opacidades reticulares periféricas pulmonares izquierdas, sin cambios. Grandes vasos mediastínicos de trayecto y calibre normal. No se observa linfonodos mediastínicos aumentados de tamaño. Linfonodos hiliares bilaterales, a derecha de hasta 7 mm. Corazón de tamaño normal. Placas de ateroma calcificado aórticas y coronarias. Secuelas de fracturas costales izquierdas. Reservorio torácico anterior izquierdo con catéter con extremo distal en vena cava superior.
Impresión: Extenso foco de condensación derecho asociado a leve derrame pleural. Nódulo pulmonar en LSI, sin cambio respecto a examen previo. Enfisema pulmonar. Ateromatosis aortocoronaria.